INFORME DE TC DE TÓRAX

HALLAZGOS:
Tráquea y bronquios principales permeables. Engrosamiento difuso de paredes bronquiales en lóbulos inferiores, asociado a opacidades centrolobulillares en árbol en brote. No observo imagen de condensación. No hay opacidades pulmonares nodulares. Tenues opacidades en vidrio esmerilado en lóbulo superior izquierdo. Adenopatías mediastínicas prevasculares, subcarinales y en hilio pulmonar izquierdo, esta última de mayor tamaño mide 14 mm. Adenopatía supraclavicular izquierda de 15 mm. Calcificación leve de la válvula aórtica, de arterias coronarias y de la aorta torácica. Vía venosa yugular derecha con extremo en vena cava superior. Aorta torácica elongada y tortuosa.

IMPRESIÓN:
Proceso inflamatorio difuso de la vía aérea con focos de bronquiolitis bibasales. Opacidad pulmonar en vidrio esmerilado, de aspecto inflamatorio, en lóbulo superior izquierdo. Ateromatosis aórtica y coronaria. Adenopatías mediastínicas y supraclavicular izquierda, en contexto de cuadro linfoproliferativo.